Tomografía computada de tórax

Hallazgos:
Pulmones adecuadamente insuflados. Árbol tráqueo bronquial permeable, de calibre conservado. No se observa foco de condensación. Leve enfisema centrolobulillar y paraseptal. Nódulo sólido bien definido en segmento basal posterior del lóbulo inferior izquierdo de 9 mm. Grandes vasos de calibre conservado. Ateromatosis cálcica de aorta, arteria subclavia izquierda y coronaria. No se observa linfonodos aumentados de tamaño. Corazón de tamaño normal. No se observa derrame pleural.

Impresión:
Enfisema pulmonar. Nódulo pulmonar de naturaleza indeterminada. Ateromatosis cálcica de aorta y de arterias coronarias.